Informe de TC de tórax
Descripción de hallazgos: Tráquea y bronquios principales permeables. Finas bandas atelectásicas bibasales. Leve enfisema centrolobulillar bilateral, sin cambios. No se observa focos de condensación. Persiste nódulo subsólido de 4 mm en el segmento apicoposterior del lóbulo superior izquierdo (imagen 93), sin cambios significativos. No se han aparecido nuevas imágenes nodulares. Superficies pleurales y pericardio sin alteraciones. Corazón de tamaño normal. Grandes vasos mediastínicos de calibre y trayecto normales. Linfonodos mediastínicos e hiliares de tamaño normal. Esqueleto visible sin lesiones óseas traumáticas ni destructivas. Pequeña hernia hiatal por deslizamiento. Catéter de reservorio en región pectoral derecha, con catéter con su extremo distal en la aurícula derecha.
Impresión: Pequeño nódulo subsólido del lóbulo superior izquierdo estable. Leve enfisema pulmonar. Hernia hiatal.